Tomografía computada de tórax
Descripción de hallazgos: Tráquea y bronquios permeables, de calibre normal. Secreciones bronquiales derecha. Parénquima pulmonar de estructura conservada, sin focos de condensación ni nódulos mayores de 3 mm. No se observa derrame pleural. Grandes vasos de trayecto y calibre conservado. Placas de ateromas calcificadas de pared aórtica y en arterias coronarias. Corazón de tamaño normal. Pericardio sin alteraciones. Linfonodos hiliares y mediastínicos normales.
Impresión: Examen sin evidencias de neumonía.